Tomografía computada de tórax
Descripción de hallazgos: Examen técnicamente adecuado, con buena opacificación de la arteria pulmonar y sus ramas. No se observan defectos de llene en el árbol arterial pulmonar compatibles con trombos. Tronco de la arteria pulmonar de hasta 38 mm de diámetro, de calibre aumentado. Cámaras cardiacas de tamaño conservado, con relación VD/VI < 1. calcificaciones coronarias. Aorta de calibre normal. Pequeñas placas parietales calcificadas en aorta y vasos supra aórticos. No se observa adenopatías mediastínicas ni hiliares. Leve engrosamiento pleural posterior derecho, inespecífico. pericardio sin alteraciones. Árbol traqueo-bronquial principal permeable. No se observa imágenes de condensación ni nódulos sospechosos. Atelectasias subsegmentarias en LM, língula y bibasales. Quiste simple de 5 mm en lóbulo superior izquierdo. Pequeña hernia hiatal, sin signos de complicación. Secuelas de fractura antigua en la sexta costilla derecha. Esqueleto torácico sin lesiones traumáticas ni infiltrativas evidentes.
Impresión: Examen sin evidencias de tromboembolismo pulmonar. Dilatación del tronco de la arteria pulmonar, que puede estar en contexto de hipertensión arterial pulmonar. Leve engrosamiento pleural posterior derecho, inespecífico. Atelectasias subsegmentarias en LM, língula y bibasales. Ateromatosis aorto-coronaria.